Informe de TC de tórax

Antecedentes clínicos:
Miastenia gravis. Timoma operado. Control.

Hallazgos:
Clips quirúrgicos en el mediastino anterior. No se observan signos de recidiva en el mediastino. No se identifican adenopatías hiliares, mediastínicas o engrosamiento pleural. Corazón y grandes vasos sin cambios. Leve cantidad de líquido pericárdico. Tráquea y bronquios permeables. Parénquima pulmonar sin focos de condensación o nódulos mayores de 4 mm. Banda atelectásica en el lóbulo medio, língula y lóbulo inferior izquierdo. Superficies pleurales normales. Suturas metálicas esternales.

Impresión diagnóstica:
Timoma operado sin signos de recidiva.